Hallazgos: Enfisema pulmonar sin cambios. Nódulos pulmonares bilaterales el mayor de ellos de 11 mm en el LSI sin variaciones al comparar con estudio previo. No se observa derrame pleural. Grandes vasos mediastínicos son sin cambios. No se observan adenopatías hiliares o mediastínicas. Se ha extirpado la lesión mediastínica anterior. Se observan clips en esta región. No se observan signos de recidiva. Hernia hiatal por deslizamiento. Pequeños nódulos tiroideo sin variaciones.
Impresión: Extirpación de la lesión del mediastino anterior. No se observan signos de recidiva. Resto sin cambios al comparar con estudio previo.